Informe de TC de tórax
Hallazgos: Tráquea y bronquios fuentes permeables. Signos de lobectomía superior derecha. Extenso enfisema centroacinar bilateral. Densidades lineales periféricas pulmonares derechas de aspecto residual. No se observa focos de condensación. No se observa derrame pleural ni neumotórax. Leve engrosamiento pleural difuso derecho, posiblemente residual. Grandes vasos mediastínicos de trayecto y calibre normales. Placas de ateroma parietales calcificadas aórticas. Corazón de tamaño normal. Calcificaciones en arterias coronarias. Linfonodos mediastínicos de tamaño normal. Clips quirúrgicos en mediastino superior derecho.
Impresión diagnóstica: Signos de lobectomía superior derecha. Enfisema pulmonar. Ateromatosis cálcica aórtica y de arterias coronarias.